Informe de TC de tórax
Hallazgos: Arbol tráqueo bronquial principal permeable. Múltiples nódulos en ambos campos pulmonares, los cuales han aumentado de tamaño respecto a examen de marzo 2013, a modo de ejemplo el nódulo ubicado en el segmento posterior del lóbulo inferior izquierdo, anteriormente medía 5 mm. y en el reciente estudio mide 7 mm. Se observan apariciones de nuevos nódulos. Cambios post actínicos en ambos ápices pulmonares. Corazón de tamaño conservado. Grandes vasos mediastínicos de trayecto y calibre conservado. El tronco de la arteria pulmonar mide 20 mm., la raíz de la aorta mide 33 mm. Pleura y .pericardio sin alteraciones. No se observan linfonodos aumentados de tamaño. No se observan lesiones óseas traumáticas ni destructivas.
Impresión diagnóstica: Control de nódulos pulmonares, que han aumentado de tamaño respecto a examen de marzo del 2013.